TOMOGRAFÍA COMPUTADA DE TÓRAX
DESCRIPCIÓN DE HALLAZGOS: Prótesis de aorta torácica ascendente, sin evidencias de extravasación del medio de contraste a nivel de la anastomosis. Hematoma peri aórtico y periprotésico que comprime parcialmente el lumen de la rama principal derecha de la arteria pulmonar, con una burbuja de gas en su interior. Hematoma retroesternal. Flap de disección en aorta descendente que comienza inmediatamente distal a la emergencia de la arteria subclavia izquierda y se extiende hasta el tercio proximal de la aorta descendente. Se encuentra parcialmente trombosado en su aspecto proximal. Árbol tráqueo -bronquial principal permeable, con un tapón mucoso que ocupa parcialmente el lumen a derecha. Tubo endotraqueal bien situado. Grandes vasos mediastínicos de configuración habitual Pulmones hipoinsuflados. Condensaciones bibasales, probablemente atelectásicas. Derrame pleural bilateral de severa cuantía a derecha y moderada a izquierda. No se observa linfonodos mediastínicos aumentados de tamaño. Corazón de aumentado de tamaño.
IMPRESIÓN: Control de disección de aorta torácica ascendente operada, con hematoma periprotesico y retroesternal. Disección de aorta descendente con flap de diseccion distal al origen de la arteria subclavia izquierda con lumen falso parcialmente trombosado. Derrame pleural bilateral y condensación atelectasica bibasal